Informe de TC de tórax
Hallazgos: Vía aérea central permeable. Multiples nódulos pulmonares de distribución al azar, el mayor de 10 mm basal derecho (imagen 115). No se observan imágenes de condensación. Leve derrame pleural bilateral mayor a derecha con pequeñas atelectasia pasiva bibasales. Corazón de tamaño normal. Grandes vasos mediastínicos de trayecto y calibre normales. No se observa derrame pericárdico. No se observan linfonodos mediastínicos aumentados de tamaño. No se observan evidentes alteraciones en la densidad de los cuerpos vertebrales. Escasa cantidad de aire en canal raquídeo. Leve neumoperitoneo.
Impresión: Múltiples nódulos pulmonares, sugerentes de diseminación secundaria pulmonar. Leve derrame pleural bilateral mayor a derecha.